TC de tórax

Hallazgos:
Tubo endotraqueal en buena posición. Tapón mucoso en el bronquio principal izquierdo. Derrame pleural bilateral de mayor cuantía que en examen previo, a izquierda presenta un componente intracisural. Condensación pulmonar en ambos lóbulos inferiores, mayor a izquierda, de mayor magnitud que en examen previo. Ha desaparecido la condensación del lóbulo medio. No se observa linfonodos mediastínicos aumentados de tamaño. Grandes vasos mediastínicos de trayecto y calibre normal. Calcificaciones parietales aorticas. Corazón levemente aumentado de tamaño. Solución de continuidad en el tercio medio de la pared torácica derecha asociada a aumento de grosor de los planos musculares subyacentes.

Impresión:
Focos de condensación en ambos lóbulos inferiores asociados a derrame pleural bilateral en mayor cuantía que en examen previo.